TOMOGRAFÍA COMPUTADA DE TÓRAX
HALLAZGOS: Árbol tráqueo-bronquial principal permeable. Grandes vasos mediastínicos de trayecto y calibre normal. Pulmones sin sombras de condensación ni nódulos. Densidades irregulares periféricas del lóbulo superior derecho de aspecto residual. Disminución de de volumen de ambos lóbulos inferiores con densidades lineales de aspecto cicatricial. No se observa derrame pleural. Se observan linfonodos de hasta 6mm en región pretraqueal, subcarinal, aortopulmonares y paracardiaco Corazón de tamaño normal.
IMPRESIÓN DIAGNÓSTICA: Examen sin signos de diseminación intratorácica.